INFORME DE TC DE TÓRAX

HALLAZGOS:
Examen técnicamente adecuado, con buena opacificación de Aorta torácica y arteria pulmonar. Grandes vasos mediastínicos de trayecto normal. La aorta ascendendente mide 27mm de diámetro, y su porción descendente alcanza los 22mm Tronco de la arteria pulmonar de 21mm de diámetro Vasos supra-aórticos permeables y de calibre normal. No se observan defectos de llene en el árbol arterial pulmonar compatibles con trombos. Cámaras cardiacas de tamaño conservado, con relación VD/VI < 1. No se observan linfonodos mediastínicos aumentados de tamaño. Conglomerado de adenopatías supraclaviculares derechas de hasta 26mm. Superficies pleurales y pericardio sin alteraciones. Árbol traqueo-bronquial principal permeable. Pulmones adecuadamente insuflados, sin imágenes de condensación ni nódulos. Escoliosis. Deformidad de la pared torácica superior. No se observa músculo esternocleidomastoídeo derecho.

IMPRESIÓN DIAGNÓSTICA:
Angiotac de torax sin hallazgos significativos.